Hallazgos:
Vía aérea principal permeable. No se observan focos de condensación. Bandas atelectásicas basales izquierdas. Nódulos pulmonares de 4 mm. en segmento apical del lóbulo superior derecho y basal anteromedial del lóbulo inferior izquierdo. Nódulo de 3 mm. en segmento superior del lóbulo inferior derecho. Opacidad nodular de 5 mm. en el segmento basal anterior del lóbulo inferior derecho. No se observa derrame pleural. Grandes vasos mediastínicos de calibre y trayecto conservados. Corazón de tamaño normal. Linfonodos mediastínicos de tamaño normal.

Impresión:
Pequeños nódulos pulmonares bilaterales de naturaleza indeterminada.